TOMOGRAFÍA COMPUTADA DE TÓRAX

HALLAZGOS:
Arbol tráqueo bronquial principal permeable. Campos pulmonares sin imágenes de condensación. Nódulo de 6 mm. adosado a la cisura menor con aspecto de un linfonodo. Bandas atelectásicas bibasales. Grandes vasos mediastínicos de trayecto y calibre normales. Corazón de tamaño normal. Algunos linfonodos paratraqueales derechos y para-aórticos de hasta 6 mm. de diámetro. Superficies pleurales y pericardio sin alteraciones. Esqueleto torácico sin lesiones destructivas.

IMPRESIÓN:
Examen sin hallazgos sugerentes de diseminación secundaria en el tórax,